Hallazgos: Examen técnicamente adecuado, con buena opacificación de la arteria pulmonar y sus ramas. No se observan defectos de llene en el árbol arterial pulmonar compatibles con trombos. Tronco de la arteria pulmonar de 32 mm de diámetro, sin cambios respecto a estudio previo. Cámaras cardiacas de tamaño conservado, con relación VD/VI < 1. Grandes vasos mediastínicos de trayecto y calibre normales. No se observan linfonodos mediastínicos aumentados de tamaño. Superficies pleurales y pericardio sin alteraciones. Árbol traqueo-bronquial principal permeable. Pulmones adecuadamente insuflados. Aumento de la densidad y extensión de las opacidades pulmonares, siendo actualmente la mayoría condensantes, de distribución periférica y en menor medida peribroncovasculares, de predominio en segmentos posteriores. Esqueleto torácico sin lesiones traumáticas ni infiltrativas evidentes. Disminución difusa de la densidad hepática, compatible con esteatosis.
Impresión: Examen sin evidencias de tromboembolismo pulmonar. Aumento del compromiso pulmonar multifocal. Esteatosis hepática.